TC de tórax
Hallazgos: Adquisición en espiración. Vía aérea principal permeable. No se observa focos de condensación. Atelectasias bibasales. Engrosamiento septal liso y del intersticio axial bilateral en lóbulo medio y lóbulos inferiores, asociado a algunas opacidades en vidrio esmerilado. No se observa nódulos pulmonares sospechosos. Leve derrame pleural bilateral. Aumento de calibre del tronco de la arteria pulmonar hasta 32 mm. Restantes vasos mediastínicos de calibre conservado. Calcificaciones parietales aórticas. Catéter central izquierdo con extremo distal en aurícula derecha. Corazón aumentado de tamaño normal. Calcificaciones extensas en arterias coronarias. No se observa derrame pericárdico. Linfonodos cervicales inferiores y mediastínicos prevasculares y paratraqueales inferiores bilaterales aumentados de tamaño hasta 16 mm. Sonda enteral avanzada a estómago. Esqueleto torácico sin lesiones infiltrativas. Fracturas del segundo al quinto arcos costales anteriores izquierdos y secuelas de fractura del tercer arco costal anterior derecho.
Impresión: Signos de edema intersticial pulmonar. Leve derrame pleural bilateral. Cardiomegalia. Dilatación de la arteria pulmonar. Ateromatosis aortocoronaria. Adenopatías mediastínicas, inespecíficas.